TC de tórax

Hallazgos:
Vía aérea principal permeable. No se observan imágenes de condensación. No se observan nódulos sospechosos. Pequeñas opacidades nodulares sub sólidas menores de 5mm en segmentos anterior del lóbulo superior derecho y en segmento superior del lóbulo inferior derecho, inespecíficas. Nódulo sólido poligonal subcisural derecho (imagen 316), que puede corresponder a un linfonodo intrapulmonar. Nódulos calcificados en lóbulo inferior derecho y lóbulo superior izquierdo, benignos. Opacidades lineales atelectásicas bibasales y en língula. Pericardio sin alteraciones. Moderado derrame pleural izquierdo y laminar derecho. Corazón de tamaño normal. Grandes vasos mediastínicas de calibre y trayecto conservados. No se observan adenopatías mediastínicas. Esqueleto torácico sin lesiones infiltrativas ni destructivas.

Impresión diagnóstica:
Derrame pleural bilateral, moderado a izquierda y laminar a derecha.